Tomografía computada de tórax

Descripción de hallazgos:
Árbol tráqueo-bronquial principal permeable. Pulmones sin imágenes de condensación. Nódulos de hasta 3 mm en segmentos anteriores de los lóbulos superiores, sin cambios. No han aparecido nuevos nódulos. Superficie pleural y pericárdica sin alteraciones. Linfonodos paraesofágicos de hasta 8 mm, sin variaciones. Signos de trombosis crónica de vena innominada. Restantes vasos mediastínicos de trayecto y calibre normales. Corazón de tamaño normal. Reservorio de quimioterapia en pared torácica anterior izquierda con extremo distal del catéter en vena cava superior.

Impresión:
Examen sin cambios respecto a estudio previo.